TC de tórax
Hallazgos: Los dos nódulos de aproximadamente 3 mm del lóbulo medio no han variado de tamaño. No se han agregado otros nódulos pulmonares. Nódulo calcificado de aspecto benigno en el segmento anterior de lóbulo superior izquierdo. Arbol traqueo bronquial principal permeable. No se observa linfonodos mediastinicos aumentados de tamaño. Estructuras vasculares mediastínicas sin alteraciones, salvo algunas placas calcificadas de las paredes aórticas. Cámaras cardiacas de tamaño normal. No se observa derrame pleural. No se observa derrame pericárdico.
Impresión: Control de Ca renal. Pequeños nódulos pulmonares de naturaleza indeterminada sin cambios.